TC de tórax

Hallazgos:
se observan defectos de llene sugerentes de trombos en ramas segmentarias de ambos lobulos superiores e inferiores. Arteria pulmonar a nivel de la bifurcación de calibre normal. Cámaras cardiacas de tamaño normal, sin desviación de septo y con relación VD/VI menor a 1. Árbol tráqueo-bronquial principal permeable. Grandes vasos mediastínicos de trayecto y calibre normal. Pulmones bien insuflados, sin imágenes de condensación ni nódulos. No se observa derrame pleural. No se observa linfonodos mediastínicos aumentados de tamaño. Neumobilia. Implantes secundarios hepáticos.

Impresión diagnóstica:
Tromboembolismo pulmonar bilateral. Neumobilia. Implantes secundarios hepáticos.